HALLAZGOS: Aorta torácica permeable, de calibre aumentado a nivel de la aorta ascendente en hasta 46 mm de diámetro, no se observan flaps de disección, hematomas intramurales, engrosamiento parietal ni úlceras. No hay calcificación de la aorta ascendente. Valvula aórtica bicúspide con rafe calcificado entre velos coronarios, apertura sistólica severamente limitada, con engrosamiento y calcificaciones de velos, la calcificación es protuyente a nivel del tracto de salida del VI, y se extiende por la fibrosa comprometiendo el velo anterior de la mitral. Los diámetros de la raíz aórtica son: Anillo 22 Senos 34 Unión seno tubular 30. Arterias coronarias de origen convencional, sin lesiones obstructivas proximales. Vasos supraaórticos permeables, de calibre normal. El arco aórtico presenta origen conjunto de TABC y carótida izquierda, diámetro de 26 mm en el segmento trasverso. Acentuada angulación del itsmo (arco "gotico"). Aorta descendente torácica elongada, con diámetro proximal de 26 mm y distal de 21 mm. Corazón de tamaño normal, no se observa derrame pericárdico. Tronco de la arteria pulmonar de calibre normal, mide 19 mm. No se identifican defectos de llene sugerentes de trombos. No se observan linfonodos mediastínicos aumentados de tamaño. Vía aérea principal permeable. En segmento basal posterior del lóbulo inferior izquierdo, se identifica una pequeña masa de 32 x 17 mm con irrigación a partir de ramas de la aorta descendente, compatible con secuestro pulmonar. Finas bandas atelectásicas en el lóbulo inferir izquierdo. No se observan focos de condensación, derrame pleural ni neumotórax. No se observan lesiones óseas de aspecto agresivo. Como variante anatómica se aprecia una vena cava superior izquierda persistente de mediano tamaño, que deberá en el seno coronario. No hay contacto directo de la tabla interna del esternón con estructuras cardíacas o grandes vasos del mediastino. Arterias coronarias de origen convencional, con dominancia derecha, sin evidenciar placa ni estenosis en segmentos evaluables.
IMPRESIÓN: Dilatación de la aorta ascendente, diámetro máximo 46 mm. Esclerosis cálcica avanzada de válvula aórtica bicúspide tipo Sievers 1. Secuestro pulmonar del lóbulo inferior izquierdo. Vena cava superior izquierda persistente.